TC de tórax
Hallazgos: Árbol tráqueo bronquial principal permeable. No se observa imágenes de condensación ni nódulos de carácter sospechoso. Superficies pleurales y pericardio sin alteraciones. Corazón de tamaño normal. Grandes vasos mediastínicos de calibre y trayecto normales. Tronco de la arteria pulmonar de 25 mm de diámetro. No se observa linfonodos mediastínicos de tamaño aumentado. Esqueleto torácico sin lesiones destructivas evidentes. Avanzados cambios degenerativos multisegmentarios. Lesión focal en el segmento hepático VI, conocida.
Impresión diagnóstica: Estudio sin evidencias de diseminación torácica de primario conocido.